TC DE TÓRAX

DESCRIPCIÓN DE HALLAZGOS:
El árbol tráqueo bronquial principal se observa permeable. No se observan linfonodos mediastínicos aumentados de tamaño. Parénquima pulmonar adecuadamente insuflado, sin alteraciones evidentes. No se observan nódulos pulmonares. No hay evidencias de derrame pleural ni pericárdico. Corazón de tamaño normal.

IMPRESIÓN:
Tomografía computada de tórax sin hallazgos de significado patológico.